TC de tórax

Hallazgos:
Las paredes bronquiales centrales están difusamente engrosadas. Se observan múltiples bronquiectasias quísticas y varicosas bilaterales de predominio izquierdo. En el lóbulo superior derecho se aprecia una cavidad de 7.9 x 2.2 cm que impresiona corresponder a una bronquiectasia quistica de gran tamaño. Esta lesión presentaba signos de infección en estudio previo de diciembre del 2009 y actualmente se encuentra sin contenido, sin engrosamiento parietal o condensación periférica. El pulmón izquierdo está disminuido de volumen, con atelectasia completa del lóbulo inferior izquierdo, en el cual también se observan bronquiectasias. Atelectasia cicatricial del lóbulo medio. Hiperinsuflación del resto del pulmón derecho, el cual presenta también signos de atrapamiento aéreo en espiración, compatible con obstrucción de la vía aérea distal. El mediastino está desviado al lado izquierdo debido a la disminución de volumen izquierdo y la hiperinsuflación derecha. Grandes vasos mediastínicos de trayecto y calibre normal. No se observan focos de condensación. No se observa derrame pleural. No se observa linfonodos mediastínicos aumentados de tamaño. Corazón de tamaño normal.

Impresión diagnóstica:
Severa enfermedad de la vía aérea con bronquiectasias quísticas y varicosas bilaterales de predominio izquierdo Severa disminución de volumen pulmonar izquierdo secuelar y atelectasia del lóbulo medio. Signos de bronquiolitis constrictiva.